Descripción de hallazgos:
Tráquea y bronquios principales permeables. Escasas secreciones traqueales. Nódulo sólido del segmento apical del lóbulo superior derecho ha disminuido significativamente de tamaño, actualmente menos de 1 mm (imagen 109). Nódulo sólido del segmento apicoposterior del lóbulo superior izquierdo, mide 2 mm (imagen 84), sin cambios significativos. No han aparecido nuevos nódulos pulmonares. Atelectasias subsegmentarias de la língula y de los lóbulos inferiores. No se observan focos de condensación ni nódulos pulmonares sospechosos. Superficies pleurales sin alteraciones. Corazón de tamaño normal. No se observa derrame pericárdico ni calcificaciones coronarias. Pericardio fino. Grandes vasos mediastínicos de trayecto y calibre normal. Aumento de tamaño de adenopatía subcarinal de 21 mm con realce heterogéneo y paratraqueal derecha de 10 mm Esqueleto tóracico sin lesiones traumáticas ni destructivas.

Impresión:
Adenopatías subcarinal y paratraqueal derecha posiblemente corresponden a implantes secundarios. Nódulos pulmonares bilaterales, uno de menor tamaño y el otro estable.